Tomografía computada de tórax

Hallazgos:
Examen técnicamente adecuado, buena opacificación del tronco arterial pulmonar y sus ramas. No se identifican defectos de lleno luminales en el árbol arterial pulmonar. Cardiomegalia leve a expensas de las cuatro cámaras. Relación VD / VI <1. Grandes vasos mediastínicos de trayecto y calibre normales. Ateromatosis aórtica y de vasos supraaórticos. Pleura y pericardio sin alteraciones relevantes. No se observan linfonodos mediastínicos ni hiliares mayores de 10 mm. Algunos linfonodos calcificados de tamaño normal, de aspecto granulomatoso secuelar. Tráquea y bronquios principales permeables. No se observan focos de condensación pulmonar. Bandas atelectásicas subsegmentarias bibasales y opacidades subpleurales en áreas dependientes, ambos fenómenos hipoventilatorios. Nódulo pulmonar sólido de 5 mm en el segmento apical del lóbulo superior derecho (imagen 60). Cambios degenerativos de la columna dorsal. Acuñamiento vertebral anterior del cuerpo vertebral T11, de aspecto degenerativo.

Impresión:
Examen sin evidencias de tromboembolismo pulmonar. Ateromatosis aórtica de vasos supraaórticos. Nódulo pulmonar sólido del lóbulo superior derecho, inespecífico. Cambios degenerativos de columna dorsal.